TC de tórax
Hallazgos: Examen técnicamente limitado por artefacto de movimiento respiratorio, mayor en las bases. Árbol traqueo-bronquial principal permeable. Múltiples condensaciones bilaterales, periféricas y peribroncovasculares, distribuidas en todos los lóbulos pulmonares, con predominio en los superiores y en el lóbulo medio, con morfología "tipo neumonía organizada". Derrame pleural laminar izquierdo. No se observa derrame pericárdico. Corazón de tamaño aumentado, secundario a dilatación de cavidades izquierdas. Grandes vasos de calibre normales. Ateromatosis aórtica, coronaria y de troncos supraórticos. Calcificación de válvula mitral. Pequeña adenopatía paratraqueal inferior derecha de 11 mm. Pequeña hernia hiatal por deslizamiento. Esqueleto torácico con múltiples lesiones en columna vertebral de aspecto degenerativo. Prótesis humeral derecha. Incurvación escoliótica de columna dorsolumbar de convexidad izquierda. Cálculos calcificados en el lumen vesicular.
Impresión: Neumonía multifocal extensa, altamente sugerente de COVID-19. Ateromatosis aórtica, coronaria y de troncos supraórticos. Derrame pleural laminar izquierdo. Dilatación de cavidades cardíacas izquierdas. Hernia hiatal. Colelitiasis.